INFORME DE TC DE TÓRAX

HALLAZGOS:
Arteria pulmonar permeable, de calibre normal, mide 27 mm a nivel del tronco, adecuadamente contrastada. No se observan defectos de llenado sugerentes de tromboembolismo pulmonar. Aorta de calibre normal. Corazón de tamaño aumentado de tamaño principalmente a expensas de cavidades izquierdas. Derrame pericardico laminar. No se observan adenopatías mediastínicas. Traquea y bronquios principales permeables. Se observa compromiso pulmonar intersticial caracterizado por engrosamiento peribroncovascular, de septos interlobulillares y de las cisuras, asociado a áreas en vidrio esmerilado de predominio basal y periférico. Numerosos nódulos pulmonares bilaterales de predominio periferico, el mayor de 10 mm en el segmento anterior del lóbulo superior derecho. Moderado derrame pleural bilateral.

IMPRESIÓN:
Examen negativo para tromboembolismo pulmonar. Hallazgos compatibles con edema pulmonar con moderado derrame pleural bilateral. Cardiomegalia. Leve derrame pericardico. Nódulos pulmonares bilaterales de naturaleza indeterminada, considerar implantes secundarios.